TC de tórax

Hallazgos:
Vía aérea principal permeable, con algunas secreciones mucosas en la tráquea. Leve engrosamiento difuso de las paredes bronquiales. Como variante anatómica se identifica bronquio traqueal derecho para el lóbulo superior. Tubo endotraqueal con extremo distal a 52 mm de la carina. Condensaciones-atelectasias basales posteriores bilaterales, asociadas a la presencia de opacidades en vidrio esmerilado peribroncovasculares de distribución parchada, bilaterales, que predominan en el segmento posterior del lóbulo superior derecho. Nódulo sólido de 8 mm en el segmento posterior del lóbulo superior derecho (imagen 148), de bordes irregulares, rodeado por escaso vidrio esmerilado periférico. Leve derrame pleural bilateral, mayor a derecha. Corazón de tamaño normal. Leve derrame pericárdico. Grandes vasos mediastínicos de calibre y trayecto normales. No se observa linfonodos mediastínicos aumentados de tamaño. Esqueleto torácico sin lesiones traumáticas ni infiltrativas. Signos de edema del tejido adiposo subcutáneo de la pared toracoabdominal. Sonda enteral avanzada a abdomen.

Impresión:
Condensaciones-atelectasias basales posteriores bilaterales asociado a opacidades en vidrio esmerilado multifocales parchadas de aspecto inflamatorio-infeccioso. Nódulo pulmonar derecho, que puede ser de origen inflamatorio. Leve derrame pleural bilateral y leve derrame pericárdico.